INFORME DE TC DE TÓRAX

HALLAZGOS:
Vía aérea principal permeable, con algunas secreciones en la tráquea y bronquios principales. No se observa focos de condensación. Tres nódulos en vidrio esmerilado en los segmentos apical del lóbulo superior derecho y apicoposterior de lóbulo superior izquierdo, de 7 y 9 mm (imágenes 23, 26 y 22). Otros pequeños nódulos sólidos de hasta 4 mm bilaterales. Mínimo enfisema pulmonar paraseptal. Bandas atelectásicas bibasales. No se observa derrame pleural. Grandes vasos mediastínicos de calibre normal. Mínima ateromatosis cálcica de la aorta descendente torácica. No se observa compromiso cálcico de la raíz aórtica ni de la aorta ascendente tubular. Extensas calcificaciones en arterias coronarias y densa calcificación del plano valvular aórtico. Corazón de tamaño normal. No se observa derrame pericárdico. No se identifica adenopatías. No se observan lesiones óseas infiltrativas. Dilatación de la pelvis renal derecha, con contenido denso, por excreción de medio de contraste de examen anterior.

IMPRESIÓN:
Nódulos pulmonares bilaterales sólidos y subsólidos bilaterales, de naturaleza indeterminada. Se sugiere controlar en tres a seis meses. Mínimo enfisema pulmonar. Ateromatosis aortocoronaria. Hidronefrosis derecha.